TC de tórax
Hallazgos: Se logra adecuado contraste a nivel de arteria pulmonar y ramas segmentarias. No se observan defectos de llene sugerentes de trombos. Arteria pulmonar a nivel de la bifurcación de calibre normal 28 mm. Cámaras cardiacas de tamaño normal, sin desviación de septo y con relación VD/VI menor a 1. Árbol tráqueo-bronquial principal permeable. Aorta torácica de calibre normal. Imagen quística enfisematosa de 10 mm en LSI. Derrame pleural laminar, con densidad en rango líquido, sin engrosamiento pleural asociado. Atelectasia pasiva basal derecha y escasas subpleural izquierda. No se observa linfonodos mediastínicos aumentados de tamaño en rango patológico. Aplastamiento vertebral parcial a nivel de T4 Y T5, sin compromiso del canal raquideo ni aumento de partes blandas asociado. Escápula izquierda con signos sugerentes de consolidación de fractura antigua.
Impresión: Examen negativo para tromboembolismo pulmonar. Derrame pleural derecho leve. Aplastamiento vertebral parcial T4 y T5. Fractura antigua de escápula izquierda.